Hallazgos: Respecto a estudio anterior se constata desaparición de los focos de condensación descritos, sugerentes de COP. En esta oportunidad se observan numerosas opacidades nodulares en vidrio esmerilado que impresionan de ubicación centrolobulillar, predominantemente en los lóbulos superiores, de hasta 8 mm de diámetro aproximados. Se observan además áreas de fibrosis priosteofitarias a derecha. Grandes vasos mediastínicos permeables, de calibre normal. La arteria pulmonar mide 23 mm. No se observan adenopatías mediastínicas, hiliares ni parietales. No se observa derrame pleural ni neumotórax. Corazón de tamaño normal. No se observa derrame pericárdico. Nódulo tiroideo izquierdo de 8 mm. Espondilosis dorsal. No se observan signos de una lesión ósea destructiva.
Impresión: Las imágenes nodulares en vidrio esmerilado sugieren un cuadro inflamatorio- infeccioso y no un compromiso metastático. Se sugiere controlar de estimarse necesario.